TC de tórax

Descripción de hallazgos:
Tráquea y bronquios principales permeables. Parénquima pulmonar adecuadamente insuflado, presentando volumen y arquitectura en límites normales. Nódulo en vidrio esmerilado puro en el segmento basal medial del lóbulo inferior derecho de 14 mm, contactando pleura postero medial (imagen 170). No observo derrame pleural, ni pericárdico. Corazón y vasos mediastínicos de calibre y trayecto normal. No hay adenopatías hiliares ni mediastínicas. Adenopatía axilar derecha de 2.5 cm con alteración de la perfusión. Nódulo mamario en cuadrantes superiores de mama derecha que debe corresponder a lesión primaria.

Impresión:
Nódulo mamario derecho, adenopatía axilar derecha. Nódulo pulmonar en vidrio esmerilado, de naturaleza indeterminada, se sugiere controlar.